Informe de TC de tórax
Hallazgos: Árbol tráqueo-bronquial principal permeable. Grandes vasos mediastínicos de trayecto y calibre normal. Placa ateromatosa calcificada en el arco aortico. Numerosos nódulos pulmonares de distribución al azar, de distintos tamaños (en un rango de pocos mm hasta 1,5 cm). Banda densa de aspecto cicatricial en el vértice del segmento apico posterior del lobulo superior izquierdo. No se observa derrame pleural. No se observa linfonodos mediastínicos aumentados de tamaño. Corazón de tamaño normal.
Impresión diagnóstica: Nódulos pulmonares bilaterales, compatibles con metástasis.